Informe de TC de tórax
Hallazgos: Tráquea y bronquios permeables y de calibre normal. Secreciones en los bronquios fuentes. Engrosamiento bronquial bilateral. Enfisema pulmonar centrolobulillar mayor en los lóbulos superiores. Nódulo pulmonar en el lóbulo medio de 5 mm, sin cambios. Pequeña opacidad focal en vidrio esmerilado en el segmento posterior del lóbulo superior derecho, también sin variaciones. Superficies pleurales normales. Grandes vasos de configuración y calibre conservado. Placas calcificadas en arterias coronarias. Corazón de tamaño normal. Linfonodos mediastínicos sin alteración.
Impresión diagnóstica: Enfisema pulmonar. Nódulo pulmonar derecho y opacidad focal sin cambios al comparar con estudio previo. Ateroesclerosis coronaria.